TC DE TÓRAX

HALLAZGOS:
Árbol tráqueo-bronquial principal permeable. Grandes vasos mediastínicos de trayecto y calibre normal, con placas calcicas parietales en arco áortico. Pulmones regularmente insuflados. Tenues engrosamientos septales interlobulillares en ápices pulmones, sugerentes de edema intersticial. Condensación - atelectasia de ambas bases pulmonares asociadas a derrame pleural bilateral leve - moderado, mayor izquierda. Nódulo calcificado basal derecho de 3,5 mm. Bandas atelectásicas bibasales. Adenopatías paratraqueales izquierdas de hasta 12 mm. de diámetro menor junto con múltiples linfonodos mediastínicos menores de 10 mm. y un linfonodo calcificado paratraqueal derecho. Corazón aumentado de tamaño e expensas principalmente de las aurículas. Aumento de la cifosis dorsal.

IMPRESIÓN DIAGNÓSTICA:
Condensación-atelectasia bibasal asociado derrame pleural bilateral mayor a izquierda. Signos de edema intersticial. Cardiomegalia.